Tomografía computada de tórax

Hallazgos:
Vía aérea central permeable. Banda de fibrosis cortical por radioterapia en lóbulo superior derecho y lóbulo medio. No observo masas o nódulos pulmonares sospechosos. No hay signos de linfangitis. Corazón y vasos mediastínicos de calibre y trayecto normal, no se observan adenopatías mediastínicas, hiliares ni axilares. Superficies pleurales, pericardio sin alteraciones. Cambios postquirúrgicos en axila y la mama derechas. No observo lesiones óseas destructivas.

Impresión:
Sin evidencia de diseminación torácica. Cambios por radioterapia en pulmón derecho.